TC de tórax
Descripción de hallazgos: Aorta torácica de trayecto y calibre conservados, sin imágenes sugerentes de disección. Las medidas de la aorta son las siguientes: - Anillo valvular: 24 mm. - Porción sinusal: 29 mm. - Unión sino-tubular: 27 mm - Aorta ascendente: 28 mm - Arco aórtico transverso: 24 mm. - Aorta descendente: 22 mm. Tronco de la arteria pulmonar de 23 mm de diámetro. No se observan defectos de llene en el árbol arterial pulmonar compatibles con trombos. Cámaras cardiacas de tamaño conservado. No se observan linfonodos mediastínicos aumentados de tamaño. Pequeña hernia hiatal por deslizamiento, con ascenso parcial del fondo gástrico. Superficies pleurales y pericardio sin alteraciones. Árbol traqueo-bronquial principal permeable. No se observan imágenes de condensación. Fenómenos hipoventilatorios en ambos lóbulos inferiores. Esqueleto torácico sin alteraciones significativas
Impresión: Pequeña hernia hiatal por deslizamiento.